INFORME DE TC DE TÓRAX
HALLAZGOS: Se observa un pequeño foco de condensación en el segmento lingular inferior. En el lóbulo inferior izquierdo se observa además algunos focos de aumento de densidad en vidrio esmerilado y densidad reticulares intralobulillares de distribución peribroncovascular. También se observa un pequeño foco de condensación lobulillar en el segmento basal posterior del lóbulo inferior izquierdo. Imágenes similares pero en menor cantidad se observan en lóbulo superior derecho, lóbulo medio y lóbulo inferior derecho. El árbol traqueo bronquial principal se observa permeable. Nódulo calcificado de 4 mm de diámetro en el segmento basal posterior del lóbulo inferior izquierdo. Grandes vasos mediastínicos sin alteraciones. No se observa linfonodos mediastínicos aumentados de tamaño. Corazón de tamaño normal. No se observa derrame pericárdico. No se observa derrame pleural.
IMPRESIÓN: Las alteraciones descritas son inespecíficas y pueden corresponder a focos infecciosos.